Tomografía computada de tórax
Hallazgos: Árbol traqueo-bronquial principal permeable. Pulmones adecuadamente insuflados, sin imágenes de condensación, con algunas bandas de aspecto residual en LII. Ha aparecido un pequeño nódulo apical derecho de 2mm Superficies pleurales y pericardio sin alteraciones. Grandes vasos mediastínicos de trayecto y calibre normales. Defecto de llene a nivel de arteria para el lóbulo inferior derecho, compatible con trombo agudo. El tronco de la arteria pulmonar mide 28mm. Corazón de tamaño normal. No se observan signos de sobrecarga ventricular. Linfonodos subcarinales han disminuído de tamaño, previamente medían hasta 25 mm, y actualmente el mayor de ellos mide 23mm en su eje menor. Linfonodos supraclaviculares izquierdos y mediastínicos paratraqueales superiores e inferiores bilaterales, prevasculares y subaórticos de menor tamaño respecto a estudio previo. A modo de ejemplo, una adenopatía subaortica que antes medía 15mm, actualmente mide 10mm. El resto de estudio no muestra cambios significativos que consignar.
Impresión diagnóstica: Signos de tromboembolismo pulmonar agudo segmentario derecho, sin signos de sobrecarga ventricular. Control de Ca gastroesofágico etapa IV, con disminución de tamaño de adenopatías supraclaviculares y mediastínicas.